Informe de TC de tórax

Hallazgos:
Vía aérea principal permeable. Leve engrosamiento bronquial. Disminución de tamaño de los focos de condensación peribroncovasculares en el lóbulo superior izquierdo, asociado a retracción pleuroparenquimatosa y dilatación bronquiolar y del foco del segmento superior del lóbulo inferior derecho, actualmente mide 11 mm (antes 15 mm). No se han agregado otros focos de condensación. Menor tamaño y número de las pequeñas opacidades nodulares en vidrio esmerilado de distribución centrolobulillar bilaterales. Disminución del mínimo engrosamiento septal. Resolución del derrame pleural bilateral. Corazón aumentado de tamaño. Mínimo derrame pericárdico. Menor tamaño del trombo en la aurícula izquierda, mide 13 x 13 x 23 mm (volumen 2 ml, antes 11 ml) Grandes vasos mediastínicos permeables y de calibre normal. Ateromatosis aórtica, con placas ulceradas en la porción torácica descendente. No se identifican linfonodos mayores de 10 mm. No se observa aparición de lesiones óseas de aspecto agresivo. Fractura antigua del aspecto lateral de la octava costilla izquierda. Pequeña hernia hiatal por deslizamiento.

Impresión:
Disminución de tamaño de los focos de condensación y de los pequeños nódulos centrolobulillares bilaterales. Cardiomegalia. Disminución de tamaño del trombo auricular izquierdo. Mínimo derrame pericárdico. Resolución del derrame pleural bilateral. Resto del estudio sin cambios.